Tomografía computada de tórax
Descripción de hallazgos: Árbol tráqueo-bronquial principal permeable. Grandes vasos mediastínicos de trayecto y calibre normal. Algunas calcificaciones parietales aórticas. Pulmones bien insuflados, sin imágenes de condensación. El nódulo subpleural del segmento basal posterior del lobulo inferior izquierdo ha desaparecido. No se observa nódulos pulmonares sospechosos. No se observa derrame pleural. No se observa linfonodos mediastínicos aumentados de tamaño. Corazón de tamaño normal. Nódulos y calcificaciones tiroideas sin variaciones
Impresión: Sin evidencias macroscópicas de diseminación de su enfermedad de base.